Hallazgos: Se compararon los nódulos ubicados en los siguientes segmentos: 30/08/2011 23/05/2011 · Apico-posterior del lóbulo superior izquierdo: 8 mm 5 mm · Língula: 13 mm 10 mm · Posterior del lóbulo inferior izquierdo: 13 mm 11mm · Posterior del lóbulo inferior derecho: 7 mm 9 mm · Superior del lóbulo inferior derecho: 17 mm 15 mm No han aparecido otros nódulos. No se observan focos de consolidación pulmonar. Superficies pleurales normales. Corazón de tamaño normal. La aorta ascendente mide 32 mm y la aorta descendente 24 mm. La arteria pulmonar principal mide 24 mm. Placas de ateroma calcificadas en la aorta. Linfonodos mediastínicos de tamaño normal. Catéter de quimioterapia en vena cava superior. Foco de esclerosis en el cuerpo vertebral de T6, sin cambios al comparar con estudio anterior.
Impresión diagnóstica: Aumento de tamaño de los nódulos pulmonares visualizados en examen anterior.